Tomografía computada de tórax

Descripción de hallazgos:
Arbol tráqueo bronquial principal permeable. Ascenso diafragmático derecho. Pulmones sin imágenes de condensación. Tenues opacidades reticulares periféricas en el lóbulo inferior derecho, inespecíficas, asociadas a pequeñas calcificaciones puntiformes. Nódulos pulmonares en segmento lateral del lóbulo medio de 4 mm paracisural (imagen 81) y basales posteriores de lóbulo inferior izquierdo (imagen 120 y 119) de 4 y 5 mm, sin cambios de tamaño ni morfología respecto a examen previo. Superficies pleurales y pericardio sin alteraciones. Ateromatosis cálcica de aorta, troncos supraaórticos y coronarias. Corazón de tamaño normal. No se observan linfonodos mediastínicos aumentados de tamaño. Pequeñas hernias diafragmáticas posteriores con contenido adiposo. No se observan lesiones óseas destructivas.

Impresión:
Examen sin cambios respecto a TC previa.